HALLAZGOS: Árbol traqueo-bronquial principal permeable. Pulmones sin imágenes de condensación. Opacidad nodular subpleural, poligonal, de 9 mm, en segmento medial del LM (imagen 163), sin cambios. Múltiples pequeños nódulos bilaterales de hasta 5 mm, de predominio basal, sin variación respecto a estudio previo. Superficies pleurales y pericardio sin alteraciones. Corazón de tamaño normal. Grandes vasos mediastínicos de trayecto y calibre normales. No se observan linfonodos mediastínicos aumentados de tamaño. Esqueleto torácico sin lesiones traumáticas ni infiltrativas evidentes. En imágenes de abdomen superior destaca disminución de la densidad del hígado.
IMPRESIÓN DIAGNÓSTICA: Nódulos pulmonares bilaterales de naturaleza indeterminada, sin cambios respecto a estudio previo. Esteatosis hepática.